Tomografía computada de tórax

Hallazgos:
Tráquea y bronquios principales permeables, con ocupación parcial del lumen del bronquio fuente izquierdo por contenido hipodenso. Traqueostomía aparentemente bien situada, con tubo endotraqueal con extremo en aproximadamente 4,8 cm de la carina. Persiste extenso neumotórax bilateral, de mayor cuantía que en examen previo, con algunos tabiques finos en su espesor. Dos tubos pleurales a cada lado, uno con extremo hacia superior y otro con extremo hacia posterior. Focos de condensación bilaterales, sin variaciones significativas. Ha mejorado parcialmente la expansión pulmonar de los lóbulos inferiores Persisten imágenes quísticas y bulas pulmonares bilaterales, especialmente en las regiones anterosuperiores, algunas de mayor tamaño que en examen previo. No se observa derrame pleural. Grandes vasos mediastínicos de calibre normal. Corazón de tamaño normal. Adenopatías cervicales, mediastínicas e hiliares sin cambios. Sonda enteral con extremo infradiafragmático.

Impresión diagnóstica:
Neumotórax bilateral tabicado de mayor cuantía que en exámenes previos. Focos de condensación bilaterales sin cambios. Signos de barotrauma pulmonar bilateral con quistes y bulas de mayor tamaño y cuantía que en exámenes previos. Resto del estudio sin variaciones significativas.